Tomografía computada de tórax

Descripción de hallazgos:
Árbol traqueo bronquial principal permeable. No se identifican imágenes de condensación. Leve enfisema paraseptal, mayor en lóbulos superiores. Engrosamiento del intersticio intralobulillar, con un patrón reticular bilateral de predominio cortical y de lóbulos inferiores. No se identifican áreas de panalización. Nódulo pulmonar sólido de 5 mm en el segmento basal anterior del lóbulo inferior izquierdo (IMG 199). Nódulo calcificado de 4 mm en segmento superior del LID, benigno. No se observa derrame pleural. Pericardio sin alteraciones. Corazón de tamaño normal. Calcificaciones coronarias. Grandes vasos mediastínicos de calibre y trayecto normales. Calcificaciones parietales de aorta y troncos supraaórticos. No se observa linfonodos mediastínicos mayores de 10 mm. No se identifica lesiones óseas de aspecto agresivo. Dilatación de la vía biliar hasta 7 mm a nivel de hepatocolédoco.

Impresión:
Enfisema pulmonar asociado a leves signos de fibrosis pulmonar. Nódulo pulmonar izquierdo de naturaleza indeterminada. Ateromatosis de aorta, coronarias y troncos supraaórticos.